Informe de TC de tórax

Hallazgos:
Árbol traqueo-bronquial principal permeable. Asimetría de la región glótica, con aumento de volumen de las partes blandas a izquierda en relación con diagnóstico de referencia. No se identifica imágenes de condensación. Persisten sin cambios significativo pequeños nódulos, uno el segmento anterior del lóbulo superior izquierdo de 2,5 mm (imagen 58) y el otro en el segmento apical de lóbulo superior derecho de 4 mm (imagen 44). Pequeño nódulo calcificado basal derecho, benigno. Superficies pleurales y pericardio sin alteraciones. Corazón de tamaño normal. Ateromatosis cálcica coronaria. Stent en arteria coronaria DA. Grandes vasos mediastínicos de trayecto y calibre normales. Calcificaciones parietales en la aorta y los troncos supraaórticos. No se observan linfonodos mediastínicos aumentados de tamaño. Acuñamiento del cuerpo vertebral L2.

Impresión:
Pequeños nódulos pulmonares, de naturaleza indeterminada, sin cambios. Ateromatosis aortocoronaria. Acuñamiento de L2.